TOMOGRAFÍA COMPUTADA DE TÓRAX
HALLAZGOS: Vía aérea principal permeable, con algunas secreciones y leve engrosamiento parietal difuso. Pulmones sin imágenes de condensación. Mínimo enfisema pulmonar paraseptal. Nódulo subpleural de 5 mm en el segmento medial del lóbulo medio (imagen 201), con aspecto de linfonodo intrapulmonar, sin cambios. No han aparecido otros nódulos. Pleuras y pericardio sin alteraciones. Corazón de tamaño normal. Calcificaciones parietales aórticas y coronarias. Grandes vasos mediastínicos de calibre y trayecto normales. No se observa linfonodos mediastínicos aumentados de tamaño. Esqueleto torácico sin lesiones traumáticas ni destructivas. Puente óseo entre quinto y sexto arco costales derechos.
IMPRESIÓN: Sin evidencia de diseminación secundaria. Ateromatosis aórtica y coronaria.